TC de tórax

Hallazgos:
Tráquea y bronquios principales de calibre conservado, permeables. Discreto engrosamiento bilateral de los bronquios segmentarios. Moderado enfisema centroacinar de predominio en lóbulos superiores y paraseptal sustancial. No se observa focos de condensación ni nódulos de carácter sospechoso. Algunos nódulos yuxtapleurales menores de 5 mm, de morfología poligonal, compatibles con linfonodos intrapulmonares. Tenues densidades micronodulares en vidrio esmerilado periféricas en los lóbulos superiores, posiblemente bronquiolitis respiratoria en relación con hábito tabáquico. Superficies pleurales lisas, sin derrame. Grandes vasos de calibre y trayecto conservado. Leve ateromatosis cálcica aórtica y de troncos supraaórticos. Corazón de tamaño conservado. No hay presencia de derrame pericárdico. No se identifica adenopatías mediastínicas. Esqueleto torácico visible sin lesiones destructivas.

Impresión diagnóstica:
Moderado enfisema pulmonar. Ateromatosis aórtica.